DESCRIPCIÓN DE HALLAZGOS:
Árbol tráqueo-bronquial principal permeable. No se observa focos de condensación. Han desaparecido los focos en vidrio esmerilado en el segmento superior del LID y las opacidades centrolobulillares con morfología en árbol en brote del segmento posterior del LSD. No han aparecido nódulos de carácter sospechoso. Pequeño nódulo subpleural de 4 mm sin cambios en el segmento basal lateral del lóbulo inferior izquierdo Superficies pleurales y pericardio sin alteraciones. Corazón de tamaño normal. Grandes vasos mediastínicos de trayecto y calibre normales. No se observa linfonodos mediastínicos aumentados de tamaño. Esqueleto torácico sin lesiones destructivas.

IMPRESIÓN DIAGNÓSTICA:
Examen sin hallazgos patológicos.